Descripción de hallazgos: Examen técnicamente adecuado, suficiente nivel de contraste a nivel del tronco de la arteria pulmonar. Defecto de lleno compatible con trombos agudos en las ramas para los segmentos, anterior del lóbulo superior derecho y para el segmento basal lateral del lóbulo inferior derecho. El tronco de la arteria pulmonar mide hasta 30 mm. Relación del VD / VI es menor a 1. Corazón de tamaño normal. Aorta y troncos supraaórticos de calibre conservado, permeables. Ateromatosis aórtica calcificada. No se observan linfonodos mediastínico dos mayores de 10 mm de diámetro menor. Árbol traqueobronquial principal permeable. Compromiso parenquimatoso bilateral caracterizada por áreas en vidrio esmerilado periférico y focos en vidrio esmerilado, de predominio de lóbulo inferior derecho, donde también se identifica un foco de condensación, algunas áreas cavitadas, sugerente de infarto pulmonar. Fractura por aplastamiento del cuerpo vertebral de T3 y de T11. Múltiples lesiones óseas osteoblásticas en cuerpos vertebrales. Aerobilia de predominio en lóbulo hepático izquierdo.
Impresión: Tromboembolismo pulmonar de aspecto agudo en segmento anterior del lóbulo superior y segmento basal lateral del lóbulo inferior derecho, asociada a leve dilatación del tronco de la arteria pulmonar. Compromiso parenquimatoso pulmonar bilateral sugerente de áreas de infarto antiguos, reagudizados en los segmentos comprendidos actualmente. Fractura por aplastamiento del cuerpo vertebral de de T3 y de T11. Múltiples lesiones osteoblásticas sugerentes de diseminación.